DESCRIPCIÓN DE HALLAZGOS: Árbol traqueo-bronquial principal permeable. En el lóbulo medio se observa una masa sólida, de contornos irregulares y espiculados, de 38 mm de diámetro mayor, con extensión hacia el segmento posterior del LSD y segmento superior del LID, que comprime parcialmente el bronquio para el segmento lateral del LM. Nódulo sólido de 5 mm en el segmento lateral del LM. (imagen 168/251). Atelectasia subsegmentaria basal posterior derecha y basal lateral izquierda. Bandas atelectásicas en LM y língula. Se ha instalado catéter de drenaje pleural derecho Derrame pleural derecho leve. Corazón de tamaño normal. Grandes vasos mediastínicos de trayecto y calibre normales. Placas de ateroma en el arco aórtico, aorta descendente y arterias coronarias. Adenopatías mediastínicas para-traqueales superior e inferior a derecha y subaórticos, de hasta 16 mm. Adenopatía hiliar derecha de hasta 11 mm. Esqueleto torácico sin lesiones infiltrativas evidentes. Acuñamiento anterior del cuerpo vertebral de L1 que impresiona secundario a fractura. Incidentalmente se observan lesiones hipovasculares hepáticas hacia la cúpula y lóbulo izquierdo, de hasta 22mm y otra hipervascular de 12 mm.
IMPRESIÓN: Masa de aspecto neoplásico con epicentro en el lóbulo medio y con extensión hacia el LSD y LID. Adenopatías mediastínicas y ipsilaterales e hiliar derecha. Leve derrame pleural derecho. Nódulo sólido de 5 mm en el segmento lateral del LM inespecífico. Fractura del cuerpo vertebral L1 con acuñamiento anterior.